Informe de TC de tórax

Hallazgos:
Derrame pleural bilateral de cuantía importante. Septos engrosados en ambos campos pulmonares, asociado a áreas de atenuación en vidrio esmerilado. Condensación de los lóbulos inferiores posiblemente por atelectasia pasiva secundaria al derrame pleural. Aumento de grosor del intersticio axial peribroncovascular. El tronco de la arteria pulmonar se observa de calibre dentro de rangos normales. No se observa defecto de llene sugerente de trombos hasta ramas segmentarias. Aorta de calibre normal con abundantes placas ateromatosas mixtas, una de ellas de aspecto polipoideo en aorta descendente proximal alcanzando un espesor de aproximadamente 9 mm. Calcificaciones en arterias coronarias. Pequeño divertículo en la aurícula derecha. Discreto crecimiento de las cámaras cardiacas.

Impresión:
Signos sugerentes de edema pulmonar secundario a falla cardíaca. Ateromatosis cálcica aórtica y coronaria.